Informe de TC de tórax

Antecedentes:
Enfermedad pulmonar intersticial. Foco de vidrio esmerilado en el lóbulo inferior derecho. Control. Se compara con tomografía de Julio de 2018.

Descripción de hallazgos:
Persisten los signos de enfermedad pulmonar intersticial caracterizado por retículo y vidrio esmerilado sin variaciones. No se han agregado signos de fibrosis. Se ha resuelto el foco de vidrio esmerilado en el lóbulo inferior derecho descrito previamente. No se observan nódulos mayores de 5 mm. Superficies pleurales normales. Corazón y grandes vasos sin cambios. Linfonodos hiliares y mediastínicos normales. Estructura ósea sin lesiones.

Impresión:
Enfermedad pulmonar intersticial sin cambios. Resolución del foco inflamatorio del lóbulo inferior derecho.